TC de tórax

Descripción de hallazgos:
Árbol traqueo-bronquial principal permeable. Múltiples pequeños nódulos pulmonares, los mayores de 3 y 4 mm en el segmento basal lateral del LII (imágenes 110 y 113). Superficies pleurales y pericardio sin alteraciones. Corazón de tamaño normal. Grandes vasos mediastínicos de trayecto y calibre normales. Catéter de quimioterapia con extremo distal en vena cava superior. No se observan linfonodos mediastínicos aumentados de tamaño. Esqueleto torácico sin lesiones traumáticas ni infiltrativas evidentes.

Impresión diagnóstica:
Control de nódulos pulmonares, sin cambios respecto a estudio previo.